Tomografía computada de tórax
Descripción de hallazgos: Árbol traqueobronquial principal permeable. Engrosamiento bronquial y bronquiolar en el lóbulo superior derecho, particular en el segmento posterior asociado a dilatación bronquial y numerosos nódulos centrolobulillares, algunos con morfología de árbol en brote. que predominan en la periferia pulmonar. Se asocia a algunos nódulos de mayor tamaño, menores de 10 mm en este mismo segmento. En la mitad inferior de ambos campos pulmonares observa retículo y aumento atenuación en vidrio esmerilado periférico, asociado a bronquiectasias por tracción, sin imágenes de panalización. Este compromiso mayor en las bases y con distribución levemente heterogénea. No se identifican focos de condensación o nódulos sospechosos. No hay evidencias de atrapamiento aéreo. Opacidad pleuropulmonares superiores con una opacidad pseudonodular apical derecha principalmente adiposa. No se observa derrame pleural. Corazón de tamaño normal. Pericardio sin alteraciones. Grandes vasos mediastínicos de trayecto y calibre normales. Calcificaciones parietales del arco aórtico. Linfonodo paratraqueal derecho prominente. No se identifica otros linfonodos aumentados de tamaño. No se aprecia lesiones óseas traumáticas ni destructivas.
Impresión: Bronquiolitis infecciosa en el lóbulo superior derecho. Enfermedad pulmonar difusa con patrón de posible UIP.